Tomografía computada de tórax

Hallazgos:
Árbol tráqueo-bronquial principal permeable. No se observa imágenes de condensación. Nódulo calcificado de 6 mm apical derecho, benigno. No se observa nódulos sospechosos. Pleura sin alteraciones. Corazón de tamaño normal. Mínimo derrame pericárdico. Grandes vasos mediastínicos de trayecto y calibre normal. Adenopatía retrotraqueal izquierda de 10 mm. Catéter yugular derecho con extremo en vena cava superior. Esqueleto sin lesiones infiltrativas.

Impresión:
Adenopatía retrotraqueal izquierda. Leve derrame pericárdico.